TC de tórax

Descripción de hallazgos:
Examen limitado parcialmente por artefacto de movimiento e hipoinsuflación pulmonar. Árbol traqueo bronquial principal permeable. Múltiples opacidades focales con atenuación en vidrio esmerilado bilaterales, con gradiente apicobasal y predominio en segmentos posteriores de los lóbulos inferiores, asociado a engrosamiento cisural y de septos interlobulillares No se observa nódulos mayores de 4 mm. Leve derrame pleural bilateral. Corazón aumentado tamaño a expensas de VI. Calcificación del anillo aórtico y extensa ateromatosis calcificada de los vasos coronarios. Leve derrame pericárdico. Aorta ascendente y descendente aumentada de calibre, mide 45 mm y 33 mm respectivamente, con presencia de placas parietales calcificadas. Resto de grandes vasos mediastínicos de calibre y trayecto conservados. No se identifica linfonodos mediastínicos aumentados de tamaño. Osteopenia difusa. Aumento de cifosis dorsal. No se observa lesiones traumáticas ni infiltrativas evidentes. Pequeña hernia hiatal.

Impresión diagnóstica:
Opacidades en vidrio esmerilado bibasales que dada su distribución, considerar como primera posibilidad edema pulmonar, y menos probablemente inflamatoria/infecciosa. Dilatación aneurismática de la aorta ascendente. Leve derrame pleural y pericárdico. Extensa ateromatosis calcificada aórtica y de vasos coronarios.